HALLAZGOS: Fracturas de arcos costales posteriores de la 7ª al 11ª costilla izquierda, con cabalgamiento, No se observa neumotórax ni derrame pleural. Tráquea y bronquios principales permeables. Bronquiectasias cilíndricas e impactación mucosa bronquial en el lóbulo superior derecho, asociadas a zonas de parénquima de menor atenuación y vasos de menor calibre. Grandes vasos mediastínicos de trayecto conservado. Calcificaciones parietales en aorta y vasos supraaórticos. Tronco de la arteria pulmonar de calibre normal. Corazón de tamaño normal. Calcificaciones en el plano valvular aórtico y en vasos coronarios. Derrame pericárdico leve, sin cambios Calcificación en tejido mamario izquierdo.
IMPRESIÓN: Fracturas de los arcos costales posteriores izquierdos, sin cambios. Leve derrame pericárdico, sin cambios significativos. Ateromatosis aortocoronaria y vasos supraaórticos.